Descripción de hallazgos:
Árbol tráqueo-bronquial principal permeable. Bronquiectasias cilíndricas el lóbulo superior derecho y lóbulos inferiores e impactaciones mucosas de la vía aérea distal. Grandes vasos mediastínicos de trayecto y calibre normal. Placas de ateroma parcialmente calcificadas en el arco aórtico. No se observa imágenes de condensación ni nódulos mayores de 5 mm. Muy tenues opacidades en vidrio esmerilado peribroncovasculares en el lóbulo superior derecho, inespecíficas, posiblemente inflamatorias. Superficies pleurales sin alteraciones. No se observa derrame pleural. No se observa linfonodos mediastínicos aumentados de tamaño. Corazón de tamaño normal. Sin derrame pericárdico. Esqueleto torácico sin lesiones infiltrativas. Secuelas traumáticas costales izquierdas. Reservorio de quimioterapia en hemitórax anterior izquierdo, con extremo de catéter en vena cava superior. Pequeña hernia hiatal por deslizamiento.

Impresión:
Bronquiectasias cilíndricas bilaterales escasas. Ateromatosis cálcica aórtica. Hernia hiatal.